Antecedentes clínicos: Bronquiectasias, hemoptisis. No se dispone de exámenes previos.
Hallazgos: Vía aérea principal permeable. Bronquiectasias cilíndricas en língula, lóbulo inferior izquierdo y de menor magnitud, en el lóbulo superior derecho. Fenómenos de impactación mucosa en la vía aérea distal, especialmente en relación a bronquiectasias del lóbulo inferior izquierdo. No se observa focos de condensación. Algunos pequeños nódulos pulmonares derechos menores de 4 mm, la mayoría calcificados. No se observa nódulos sospechosos. No se observa derrame pleural. Grandes vasos mediastínicos de calibre conservado. Corazón de tamaño normal. Linfonodos mediastínicos de tamaño normal. Esqueleto torácico sin lesiones destructivas.
Impresión: Bronquiectasias bilaterales, mayor a izquierda.